Informe de TC de tórax
Hallazgos: Árbol tráqueo bronquial principal permeable. Bronquiectasias quísticas y cilíndricas en al língula, y lóbulo superior derecho. Acentuada alteración de la arquitectura pulmonar a derecha, caracterizada por atelectasia cicatricial del lóbulo superior y segmento superior del lóbulo inferior, áreas de hiper insuflación compensatoria, pequeños focos de consolidación y algunas lesiones calcificadas, en el contexto de secuelas de enfermedad granulomatosa antigua conocida. Opacidad nodular subpleural en el lóbulo superior izquierdo, en este mismo contexto. No observo derrame pleural ni pericárdico. No observo adenopatías mediastínicas. Corazón y grandes vasos de calibre normal, desviados a la derecha por la disminución de volumen ya descrita, que también desvía la tráquea.
Impresión: Importante distorsión de la arquitectura pulmonar derecha, secuelar. Bronquiectasias bilaterales.